Informe de TC de tórax

Hallazgos:
Tráquea y bronquios permeables y de calibre normal. En el parénquima pulmonar no se observan focos de condensación ni nódulos. Superficies pleurales normales, sin derrame. Grandes vasos de configuración y calibre conservado. Corazón de tamaño normal. No se observan linfonodos hiliares o mediastínicos aumentados de tamaño. Linfonodos axilares izquierdos aumentados de tamaño, el mayor de ellos de 2.5 cm.

Impresión:
Adenopatías axilares izquierdas.